HALLAZGOS: Árbol traqueo-bronquial principal permeable. Parénquima pulmonar sin imágenes de condensación. Nódulo sólido de 3 mm en el segmento apicoposterior del LSI (imagen 113). Pequeños nódulos en vidrio esmerilado de 4 mm en el segmento apical del lóbulo superior derecho (imagen 65) y en el segmento apicoposterior de lóbulo superior izquierdo de 5 mm (imagen 76). Trazas de enfisema centrolobulillar. Superficie pleural y pericardio sin alteraciones. Corazón de tamaño normal. Grandes vasos mediastínicos de trayecto y calibre normales. Linfonodos mediastínicos de tamaño conservado. No se identifica lesiones óseas traumáticas ni destructivas
IMPRESIÓN DIAGNÓSTICA: Pequeños nódulos pulmonares de naturaleza indeterminada.